TOMOGRAFÍA COMPUTADA DE TÓRAX

DESCRIPCIÓN DE HALLAZGOS:
Árbol tráqueo bronquial principal permeable. Pulmones adecuadamente insuflados, sin imágenes de condensación. Múltiples nódulos subpleurales en ambos campos con aspecto de linfonodos intrapulmonares. Corazón de tamaño aumentado. Superficies pleurales y pericardio sin alteraciones. Aorta de diámetro conservado, con placas de ateroma calcificado en su arco y porción descendente. La aorta ascendente mide 39 mm y la aorta descendente 27 mm. No hay calcificaciones de la aorta ascendente. No observo contacto directo entre la cara posterior del esternón y estructuras cardíacas o grandes vasos del mediastino, y existe un plano de clivaje adiposo a este nivel. Arterias coronarias derecha e izquierda con placas de ateroma, en esta última se extienden hacia ramas más distales. Arteria pulmonar dilatada, mide 34 mm. Placas de ateroma en el inicio del tronco braquicefálico derecho y carótida izquierda. Calcificación de 11 mm en el hilio derecho, que pudiese corresponder a una adenopatía calcificada. Cambios degenerativos en columna dorsal. No se observa lesiones traumáticas ni destructivas.

IMPRESIÓN:
Signos de hipertensión pulmonar. Ateromatosis calcica de la aorta, arterias coronarias e inicio de los vasos supraaórticos. Pequeños nódulos pulmonares con aspecto de linfonodos.